Descripción de hallazgos: Árbol tráqueo-bronquial principal permeable. Grandes vasos mediastínicos de trayecto y calibre normal. Mínima ateromatosis cálcica aórtica. No se visualizan focos de condensación. Pequeños nódulos pulmonares sólidos bilaterales, el mayor de ellos de 4 mm subpleural en el lóbulo inferior izquierdo (imagen 153). En el lóbulo inferior izquierdo se observan dos opacidades focales nodulares con atenuación en vidrio esmerilado, la mayor de ellas de 8 mm. No se observa derrame pleural. No se observan adenopatías mediastínicas ni hiliares. Corazón de tamaño normal. No se visualizan derrame pericardio. Esqueleto óseo sin lesiones de aspecto agresivo. Calcificaciones ganglionares en la axila izquierda.
Impresión diagnóstica: Nódulos subsólidos en la base del hemitórax izquierdo, inespecíficos. Se sugiere controlar en 3 meses.